Hallazgos: Tráquea y bronquios principales permeables, de calibre normal. Múltiples focos en vidrio esmerilado pequeños, algunos redondeados, de predominio periférico, en todos los lóbulos, además hay algunos pequeños focos de condensación peribroncovasculares bilaterales centrales. Cisura accesoria en la língula. Sin derrame pleural ni neumotórax. Nódulo en mediastino anterior, de bodes bien definidos, con densidad de partes blandas, mide hasta 19 x 23 x 28 mm en sus diámetros transverso, anteroposterior y cefalocaudal, respectivamente, sin calcificaciones ni alteraciones del tejido adiposo circundante. No se observa linfonodos mediastínicos mayores de 10 mm. Corazón de tamaño conservado. Sin derrame pericárdico. Calcificaciones parietales en vasos coronarios Tronco de la arteria pulmonar de 32 mm. Ateromatosis calcificada en aorta y vasos supraaórticos. Esqueleto torácico sin lesiones traumáticas. Alteración difusa de la densidad ósea, posiblemente contexto de nefropatía crónica. No se visualiza glándula tiroides, en el lecho se identifican 4 nódulos redondeados con densidad de partes blandas de hasta 22 mm, posiblemente glándulas paratiroides hipertróficas. Clip quirúrgico adyacente. Hernia hiatal por deslizamiento, con fondo gástrico ascendido al tórax. Atrofia y múltiples quistes en ambos riñones. Calcificaciones esplénicas.
Impresión: Hallazgos descritos en el parénquima pulmonar son altamente sugerentes de neumonía por covid-19. Nódulo de mediastino anterior, indeterminado. Dilatación del tronco de la arteria pulmonar. Ateromatosis aortocoronaria y de vasos supraaórticos. Hernia hiatal.